Descripción de hallazgos:
Se obtiene contraste suficiente en el tronco de la arteria pulmonar y sus ramas. El tronco de la arteria pulmonar se observa de calibre normal. No se observa defecto de llene sugerente de trombos hasta ramas segmentarias. Cámaras cardíacas de tamaño dentro de rangos normales. La relación ventrículo derecho - ventrículo izquierdo es menor a 1. Derrame pleural bilateral de leve a moderada cuantía. Atelectasia casi global de ambos lóbulos inferiores. El árbol tráqueo bronquial principal de observa permeable. Acúmulo de secreciones a nivel de la carina. Hernia diafragmática con contenido adiposo en el seno costofrénico posterior izquierdo. Pequeñas calcificaciones en las comisuras de los velos valvulares aórticos. Aumento de densidad del tejido adiposo mediastínico y pequeña colección líquida de mediastino anterior compatible con cambios postquirúrgicos. En el aspecto posterior de ambos hemitórax se observa imágenes aguzadas hiperdensas que desplazan el tejido adiposo extra-pleural, los que pudieran corresponder a pequeños hematomas postquirúgicos de la pared torácica.